TC de tórax

Descripción de hallazgos:
Examen limitado por artefacto de movimiento. Árbol tráqueo-bronquial principal permeable. Grandes vasos mediastínicos de trayecto y calibre normal. Vena ácigos dilatada, de 13 mm. Pulmones bien insuflados. Opacidades parcheadas en vidrio esmerilado en ambos lóbulos inferiores. No se observa nódulos pulmonares sospechosos. Linfonodo intrapulmonar adyacente a la cisura pleural menor. Derrame pleural bilateral leve. Adenopatía en espacio en cadena mamaria interna derecha de 8 mm. Corazón de tamaño normal. Vena umbilical dilatada. Ascitis. Columna dorsal con cambios degenerativos.

Impresión:
Sin evidencias de metastasis pulmonares. Adenopatia en cadena mamaria interna derecha. Signos de hipertension portal.